TOMOGRAFÍA COMPUTADA DE TÓRAX
HALLAZGOS: Vía aérea principal permeable. No se identifican imágenes de condensación ni nódulos sospechosos. Pericardio sin alteraciones. No se observa derrame pleural. Grandes vasos mediastínicos de calibre y trayecto normales. Corazón de tamaño normal. No se identifican linfonodos mediastínicos aumentados de tamaño. Esqueleto torácico sin lesiones infiltrativas evidentes. Cambios de aspecto secuelar en relación al 4º arco costal anterior derecho, sin cambios.
IMPRESIÓN DIAGNÓSTICA: Examen sin evidencia de diseminación torácica.